Tomografía computada de tórax

Descripción de hallazgos:
Neumotórax marginal derecho. Moderado derrame pleural bilateral, simétrico. Condensación y atelectasia en ambos lóbulos inferiores asociado al derrame. Grandes vasos de trayecto y calibre normal. Corazón de tamaño normal. Linfonodos hiliares y mediastínicos sin alteraciones.

Impresión diagnóstica:
Moderado derrame pleural bilateral. Condensación y atelectasia en lóbulos inferiores asociado al derrame. Discreto neumotórax derecho.